Descripción de hallazgos: Árbol traqueobronquial principal permeable. Signos de enfermedad pulmonar intersticial con opacidades reticulares periféricas, vidrio esmerilado y leve engrosamiento irregular de septos interlobulillares. Signos de fibrosis caracterizada por bronquiectasias por tracción y panal. Las alteraciones presentan predominio basal y tienen distribución heterogénea. No se observan micronódulos o signos de atrapamiento aéreo. Al comparar con el estudio previo no se observan cambios perceptibles. Parénquima pulmonar sin imágenes de condensación ni nódulos sospechosos. Superficies pleurales y pericardio sin alteraciones. Corazón de tamaño normal. Grandes vasos mediastínicos de trayecto normales. Tronco de la arteria pulmonar aumentado de diámetro, mide 32 mm. La relación arteria pulmonar - Aorta es menor de 1. Algunas placas calcificadas en el arco aórtico y arterias coronarias. Linfonodos paratraqueal inferior derecho levemente aumentado de tamaño de 12 mm. Imagen densa alargada de hasta 45 mm en reconstrucción de ubicación subaórtica, de aspecto no agresivo, que por su morfología puede corresponder a un linfonodo. No se aprecia lesiones óseas traumáticas ni destructivas.
Impresión: Enfermedad pulmonar intersticial consistente con neumonía intersticial usual (UIP). Leve aumento de calibre de la arteria pulmonar. Aterosclerosis aórtica y coronaria.